Informe de TC de tórax
Hallazgos: Árbol traqueobronquial principal permeable. Algunas secreciones traqueobronquiales. Han disminuido las opacidades nodulares centrolobulillares, así como los numerosos focos de relleno alveolar de ambas bases pulmonares, particularmente las descritas en el lóbulo inferior izquierdo. En control actual se han agregado pequeños focos en vidrio esmerilado y nódulos centrolobulillares peribronquiales en el lóbulo superior izquierdo. Persiste el engrosamiento de los septos y retículo subpleural de predominio en bases, que no ha variado significativamente. No se aprecia derrame pleural ni pericárdico. Corazón de tamaño normal. Calcificaciones coronarias, en el arco aórtico y aorta descendente. Numerosos linfonodos mediastínicos menores de 10 mm, sin cambios. Resto del estudio sin nuevos hallazgos.
Impresión diagnóstica: Disminución de la mayoría de los focos de relleno alveolar y de las opacidades centrolobulillares bilaterales de aspecto infeccioso-inflamatorio. Solo se han agregado pequeños focos en el LSI.